Informe de TC de tórax
Hallazgos: Árbol traqueo-bronquial principal permeable. Opacidades multifocales con densidad en vidrio esmerilado, de predominio periférico, bilaterales. Alguna confluyen en relación a focos de condensación periféricos de predominio basal. No se observa derrame pleural ni pericàrdico. No se observa neumotórax. Corazón de tamaño normal. Grandes vasos mediastínicos de trayecto y calibre normales. No se observan linfonodos mediastínicos aumentados de tamaño. Esqueleto torácico sin rasgos de fractura recientes, ni lesiones óseas destructivas.
Impresión: Compatible con neumonía multifical bilateral, altamente sugerente de infección por Covid -19.